Tomografía computada de tórax
Hallazgos: Examen técnicamente adecuado, con buena opacificación de la arteria pulmonar y sus ramas. No se observan defectos de llene endovasculares en el árbol arterial pulmonar compatibles con trombos. Tronco de la arteria pulmonar de 22 mm de diámetro. Relación VD/VI < 1. Ambos valores en rango normal. Aorta ascendente levemente aumentada de calibre hasta de 41 mm. Origen directamente de la aorta, entre la carótida común y subclavia izquierdas, de la arteria vertebral ipsilateral. Corazón de tamaño normal. No se observa derrame pericárdico. No se observan linfonodos mediastínicos aumentados de tamaño. Árbol traqueo-bronquial principal permeable. Parénquima pulmonar sin imágenes de condensación ni nódulos mayores de 4 mm. Discreto enfisema centrolobulillar de predominio en ambos lóbulos superiores. Bandas atelectásicas subsegmentarias hacia el aspecto posterior del LID, de aspecto secuelar. No se observa derrame pleural.
Impresión diagnóstica: Examen negativo para tromboembolismo pulmonar. Leve dilatación de aorta ascendente. Discreto enfisema pulmonar.